Informe de TC de tórax

Hallazgos:
Arbol traqueobronquial principal se observa permeable. Pulmones bien insuflados. Opacidades lineales bilaterales de predominio en los segmentos posteriores de los lóbulos inferiores de ambos pulmones de aspecto secuelar o atelectásico. No se observan claros focos de condensación evidentes en este examen. En el segmento posterior del lóbulo superior derecho se observa opacidad lineal de engrosamiento septal de aspecto secuelar o atelectásico. Pequeño nódulo calcificado en el segmento ápico-posterior de lóbulo superior izquierdo, que mide 1 mm. En el segmento superior del lóbulo inferior derecho se identifica otro nódulo de 2 mm de diámetro mayor. No se identifican claras imágenes de condensación en estas proyecciones. No se identifican linfonodos aumentados de tamaño mediastínicos. No hay signos de derrame ni neumotórax. Silueta cardiaca de tamaño normal. Calcificaciones coronarias y aórticas.

Impresión:
Opacidades pulmonares bilaterales de aspecto secuelar atelectásico. Nódulos pulmonares bilaterales de naturaleza indeterminada. Ateromatosis aórtica cálcica y coronaria.